Tomografía computada de tórax
Descripción de hallazgos: Árbol tráqueo-bronquial principal permeable. Grandes vasos mediastínicos de trayecto y calibre normal. Calcificaciones parietales aórticas. Pulmones bien insuflados, sin imágenes de condensación. Densidades reticulares e irregulares periféricas en ambos pulmones de predominio basal, asociadas a septos interlobulillares engrosados y algunas bronquiolectasias por tracción, estas últimas indicando fibrosis. No se observa panal.} En el lóbulo superior derecho y en menor grado en lobulo medio se observa densidades micronodulares agrupadas, con distribución periflinfática. Pequeños nodulos pulmonares solidos bilaterales, la mayoría de ellos adosados a la superficie pleural, con aspecto de linfonodos intrapulmonares. Linfonodos mediastínicos e hiliares bilaterales discretamente aumentados de tamaño. No se observa derrame pleural. Corazón de tamaño normal.
Impresión diagnóstica: Enfermedad pulmonar intesticial con elementos de fibrosis, con patrón no típico de UIP. Adenopátías hiliares y mediastínicas bilaterales asociadas a patron micronodular de distribución perilinfatica ¿Sarcoidosis? Ateromatosis aórtica.